Hallazgos:
Árbol tráqueo-bronquial principal permeable. Discreta dilatación de la arteria pulmonar. Patrón de atenuación en mosaico en ambos pulmones, sin diferencias de calibre de los vasos pulmonares entre las áreas de distinta atenuación. No se observa signos de fibrosis. Bandas atelectasicas en el lobulo inferior izquierdo. Nódulo de 5 mm en el lobulo inferior derecho. No se observa derrame pleural. Cámaras cardiacas de tamaño normal. Calcificaciones en arterias coronarias No se observa linfonodos mediastínicos mayores de 1 cm en el eje menor. Corazón de tamaño normal.

Impresión diagnóstica:
Probable hipertensión pulmonar. Enfermedad pulmonar difusa, sin signos de fibrosis. Puede corresponder a patología infecciosa por germen oportunista o bien enfermedad pulmonar por su enfermedad de base o por toxicidad a drogas. Pequeño nódulo pulmonar de naturaleza indeterminada.